TC de tórax
Descripción de hallazgos: Se logra moderado contraste a nivel de arteria pulmonar y ramas segmentarias. No se observan defectos de llenado sugerentes de trombos. Arteria pulmonar a nivel de la bifurcación de calibre normal. Cámaras cardiacas de tamaño normal, sin desviación de septo y con relación VD/VI menor a 1. Árbol tráqueo-bronquial principal permeable. Aorta torácica sin alteraciones parietales, y de calibre normal. Grandes vasos mediastínicos de trayecto y calibre normales. Pulmones bien insuflados, sin imágenes de condensación ni nódulos. Pequeñas bandas atelectásicas basales izquierdas. No se observa derrame pleural. No se observa linfonodos mediastínicos aumentados de tamaño.
Impresión: Examen sin evidencia de tromboembolismo pulmonar actual. NOTA: Se informa de inmediato personalmente a médico tratante el resultado del examen.